Informe de TC de tórax

Descripción de hallazgos:
Hidroneumotorax izquierdo tabicado. Parte del neumotórax se ha tabicado en la región anterior y lateral, lo que se asocia a leve cantidad de líquido pleural con un lóculo de 7 x 3 cm Tubo de drenaje con extremo distal en región posterior y media del espacio pleural izquierdo en la región inferolateral. Hay un lóculo posteroinferior y medial de 50 x 20 cm, sin relación directa con el drenaje, sin embargo de leve menor tamaño que examen previo El engrosamiento de pleura visceral se mantiene sin mayores variaciones. Condensación de segmentos posteriores del lóbulo inferior izquierdo sin mayores variaciones. Pequeñas opacidades en vidrio esmerilado, mal definidas, en segmentos anterior del LSD, medial del LM, basal lateral y basal posterior del LID, sin cambios. Linfonodos mediastínicos levemente aumentados de tamaño. El mayor de 9 mm de diámetro menor en ventana aortopulmonar, sin cambios. Corazón de tamaño normal. Grandes vasos mediastínicos de trayecto y calibre normales.

Impresión:
Hidroneumotorax tabicado a izquierda, con leve menor tamaño del lóculo posteroinferior. Persistencia de engrosamiento de la pleura visceral. Focos de condensación pulmonares sin cambios.